Tomografía computada de tórax
Hallazgos: Examen técnicamente adecuado, con buena opacificación de la arteria pulmonar y sus ramas. Defecto de llene en la rama para el segmento lingular superior, compatible con trombo de aspecto agudo. Tronco de la arteria pulmonar de 20 mm de diámetro. Cámaras cardiacas de tamaño conservado, con relación VD/VI < 1. No se observa derrame pericárdico. Grandes vasos mediastínicos de trayecto y calibre habitual. Leve ateromatosis aórtica y vasos supraaórticos. Adenopatía subcarinal, sin cambios. No se ha agregado derrame pleural. Árbol traqueo-bronquial principal permeable. Se mantiene de similar extensión y densidad el compromiso pulmonar bilateral, con similares características. Esqueleto torácico sin lesiones de aspecto agresivo. Fracturas costales antiguas izquierdas, conocidas, sin cambios.
Impresión diagnóstica: Tromboembolismo pulmonar agudo segmentario izquierdo, sin signos de sobrecarga ventricular derecha. Resto del estudio sin cambios.